Hallazgos:
Examen técnicamente adecuado, con buena opacificación de la arteria pulmonar y sus ramas. No se observan defectos de llene en el árbol arterial pulmonar compatibles con trombos. Tronco de la arteria pulmonar de 28 mm de diámetro. Dilatación ventricular izquierda, con relación VD/VI < 1. No se observa la masa auricular izquierda presente en el examen previo. Cambios postquirúrgicos con leve derrame pericárdico asociado a edema y aumento de atenuación del tejido adiposo del mediastino anterior con clips quirúrgicos en ubicación prevascular y mínimo pneumomediastino y tubo de drenaje anterior al ventrículo derecho. Electrodos epicárdicos. Grandes vasos mediastínicos sin alteraciones. Placas de ateroma calcificadas en aorta, ramas supraaórticas y arterias coronarias, sin cambios. Adenopatías subcarinales de hasta 14 mm. Leve derrame pleural bilateral con tubos de drenaje bilaterales. Mínimo neumotórax laminar a izquierda. Árbol traqueo-bronquial principal permeable. Algunas secreciones traqueales en su porción declive. Atelectasias subsegmentarias basal posterior y lateral del LID y parcial de los segmentos basales del LII. Engrosamiento del intersticio axial y periférico con septos y áreas parcheadas de atenuación en vidrio esmerilado difusas en ambos pulmones con mayor compromiso de las porciones declives, signos sugerentes de edema pulmonar. Alambres de estereotomía indemnes. Esqueleto torácico sin lesiones. Persisten sin cambios las lesiones de aspecto quístico hepáticas y renales izquierdas.

Impresión diagnóstica:
Examen sin evidencias de tromboembolismo pulmonar. Signos de edema pulmonar intersticial. Leve derrame pericárdico. Leve derrame pleural bilateral asociado a mínimo neumotórax a izquierda. Atelectasias parciales de ambos lóbulos inferiores Adenopatías mediastínicas probablemente en contexto postquirúrgico.